TC de tórax
Descripción de hallazgos: Árbol traqueo-bronquial principal permeable. Focos parcheados de vidrio esmerilado, bilaterales, de predominio basal. No se observan focos de condensación. Escaso derrame pleural derecho. No se identifica derrame pleural a izquierda. Derrame pericárdico de moderada cuantía. Corazón de tamaño aumentado, de predominio VI. Grandes vasos mediastínicos de trayecto y calibre normales. Adenopatías paratraqueales anteriores de hasta 16 mm, sin cambios significativos. No se observan lesiones de aspecto destructivo en el esqueleto torácico.
Impresión diagnóstica: Hallazgos sospechosos de neumonía COVID-19. Derrame pericárdico de moderada cuantía y escaso derrame pleural derecho. Resto sin modificaciones significativas.